TC de tórax

Hallazgos:
Se obtuvo adecuado contraste del territorio arterial pulmonar con la inyección de contraste endovenoso. No se observa defectos de llene hasta el nivel segmentario. Cardiomegalia global, de carácter leve. Relación VD-VI menor a uno. Aorta torácica de calibre normal. Arbol traqueobronquial principal permeable. Focos de relleno alveolar periféricos en ambos lóbulos superiores, mayor a izquierda. Atelectasia pasiva. Derrame pleural bilateral mayor a derecha. No se demuestra realce de las hojas pleurales ni signos de encapsulamiento. No observo derrame pericárdico.

Impresión:
Sin evidencias de tromboembolismo pulmonar actual. Atelectasia pasiva de ambos lóbulos inferiores. Derrame pleural bilateral mayor a derecha. Focos de relleno alveolar pulmonares, pueden ser de origen infeccioso.